Descripción de hallazgos: Neumotórax izquierdo de escasa cuantía. Tubo endotraqueal en posición adecuada. Línea venosa insinuándose en vena cava superior. Derrame pleural bilateral laminar. Condensaciones pulmonares perifericas en ambos lóbulos inferiores. El árbol traqueobronquial principal se observa permeable. Calcificaciones parietales aórticas. Cámaras cardiacas de tamaño normal. Enfisema subcutáneo en la pared torácica.